Descripción de hallazgos: Árbol tráqueo-bronquial principal permeable. Grandes vasos mediastínicos de trayecto y calibre normal. Ateromatosis cálcica de aorta y arterias coronarias. Enfisema centrolobulillar y paraseptal, con una bula paramediastinica de aproximadamente 5 cm en relación al segmento anterior del lobulo superior derecho. Fina banda atelectasica en el segmento basal anterior del lobulo inferior derecho. Se identifica al menos 10 pequeños nodulos pulmonares, algunos de ellos calcificados de aspecto benigno y otros de naturaleza indeterminada. El de mayor tamaño mide 5 mm y se ubica en el segmento anterior del lobulo superior izquierdo. No se observa derrame pleural. No se observa linfonodos mediastínicos aumentados de tamaño. Corazón de tamaño normal.